Informe de TC de tórax
Descripción de hallazgos: Traquea y bronquios principales permeables. Aorta y tronco de la arteria pulmonar de calibre normal. Corazón de tamaño normal. No se observan adenopatías mediastínicas. Adenopatía hiliar derecha de 11 mm. En el segmento apical del lóbulo inferior derecho se observa un nódulo de 12 mm de diámetro, rodeado de un área en vidrio esmerilado. Adyacente a el se observan al menos 3 nódulos satélites. Se observan dos Nódulos de 2 mm en el lobulo medio. No se observa derrame pleural.
Impresión diagnóstica: Nódulo pulmonar derecho posiblemente de origen infeccioso. Se sugiere control post tratamiento. Pequeños nódulos de naturaleza indeterminada en lóbulo medio.